INFORME DE TC DE TÓRAX

HALLAZGOS:
Árbol traqueo-bronquial principal permeable. No se observa focos de condensación ni nódulos pulmonares de carácter sospechoso. Atelectasia subsegmentaria en língula y en el lóbulo inferior izquierdo. Superficies pleurales y pericárdica sin alteraciones. Corazón de tamaño normal. Grandes vasos mediastínicos de calibre y trayecto normales. No se observa linfonodos mediastínicos ni hiliares aumentados de tamaño. Linfonodos retropectorales y axilares izquierdos de hasta 7 mm, de morfología redondeada. Esqueleto torácico sin lesiones traumáticas ni infiltrativas evidentes. Nódulo sólido mamario izquierdo de 17 mm.

IMPRESIÓN:
Examen sin evidencias de diseminación intratorácica de primario conocido. Nódulo sólido mamario izquierdo, concordante con diagnóstico de referencia, asociado a pequeñas adenopatías axilares ipsilaterales.